Tomografía computada de tórax

Descripción de hallazgos:
Árbol traqueo bronquial principal de calibre normal y permeable. La masa pulmonar en el segmento superior del lóbulo inferior izquierdo mide actualmente 41 mm en su eje longitudinal máximo (antes media 36 mm), sus contornos presentan algunas espiculaciones y tiene una amplia superficie de contacto pleural de hasta 4 cm aproximadamente. Aparición de un nodulo periferico de 7 mm en el lobulo inferior izquierdo. Los nódulos menores a 5 mm de diámetro del segmento posterior del lóbulo superior derecho permanecen sin cambios. Densidades reticulares intra lobulillares con pequeñas bronquiolectasias por tracción en ambas bases permanecen sin cambios. No se observa derrame pleural ni neumotórax. Aorta torácica, tronco de arteria pulmonar y troncos arteriales supra aórticos de calibre normales. Placas de ateromatosis cálcica parietales aórticas. Corazón de tamaño normal sin derrame pericárdico. Calcificaciones en arterias coronarias. No se observan linfonodos mediastínicos mayores a 10 mm.

Impresión:
Aumento de tamaño de la masa pulmonar y aparición de nódulo pulmonar satélite. Los nódulos pulmonares derechos persisten sin cambios.